Tomografía computada de tórax
Hallazgos: Artefacto por movimiento respiratorio, que degrada la calidad de imagen. Árbol traqueo-bronquial principal permeable. Bronquiectasias cilíndricas en lóbulo medio y en los segmentos apical y posterior de lóbulo superior derecho, en este último segmento con ocupación endoluminal distal por contenido calcificado sugerente de broncocele. Pequeñas bronquiolectasias periféricas en los lóbulos inferiores, mayor a izquierda asociadas a tenues opacidades en esmerilado antecedentes. Sin imágenes de condensación ni nódulos sospechosos. Patrón en mosaico bilateral por atrapamiento aéreo. Superficies pleurales y pericardio sin alteraciones. Corazón de tamaño normal. Grandes vasos mediastínicos de trayecto y calibre normales. No se observan linfonodos mediastínicos aumentados de tamaño. Linfonodo paratraqueal derecho calcificado. Linfonodos hiliares bilaterales de hasta 13 mm a izquierda y linfonodos axilares bilaterales de hasta 15 mm. Leve bocio Esqueleto torácico sin lesiones traumáticas ni infiltrativas evidentes. Cálculo vesicular calcificado. Nódulo renal izquierdo de aspecto quístico de 7 mm.
Impresión: Bronquiectasias y signos de bronquiolitis obliterante. Adenopatías hiliares y axilares bilaterales. Leve bocio. Colelitiasis.